Hallazgos: Traqueostomía con cánula traqueal bien situada. Árbol traqueo-bronquial principal permeable, con leve engrosamiento parietal bronquial difuso. Pulmones adecuadamente insuflados, sin imágenes de condensación ni nódulos sospechosos. Atelectasias subsegmentarias del segmento posterior del LSD y en porciones declive del LID. Leve derrame pleural derecho. Corazón de tamaño normal, sin derrame pericárdico. Calcificaciones coronarias. Grandes vasos mediastínicos de calibre normal. Origen común del tronco braquiocefálico y de la arteria carótida común izquierda, como variante anatómica. Ateromatosis parcialmente calcificada del arco aórtico. Catéter venoso subclavio izquierdo con extremo distal en vena cava superior. Defectos de llene centrales en las ramas arteriales pulmonares subsegmentarias hacia los segmentos basales posterior del LID y lateral del LII, compatibles con trombosis. Leve neumomedistino paratraqueal y paraesofágico. Enfisema de partes blandas del espacio visceral y carotídeo al nivel de la traqueostomía. No se observan linfonodos mediastínicos ni hiliares aumentados de tamaño. Sonda enteral con extremo distal en bulbo duodenal. Esqueleto torácico sin lesiones infiltrativas ni traumáticas.
Impresión diagnóstica: Tromboembolismo pulmonar agudo subsegmentario bibasal, sin signos de sobrecarga ventricular derecha. Leve neumomediastino y enfisema de partes blandas cervical anterior, Leve derrame pleural derecho. Ateromatosis aórtica y coronaria.